Hallazgos:
Arbol traqueobronquial principal permeable. Nódulo de 3 mm en segmento anterior del lóbulo superior derecho. Nódulo de 4,8 mm en segmento lateral de lóbulo medio y otro de 4 mm en este mismo segmento. Bandas finas, de aspecto atelectásico en ambas bases pulmonares. No observo derrame pleural. Abundantes adenopatías mediastínicas de distribución paratraqueal superior, inferior, subcarinales y aortopulmonares, que miden entre 10 y 17 mm de diámetro, no confluentes. También hay adenopatías en ambos hilios pulmonares. La aorta y la arteria pulmonar se presentan de calibre normal y permeables. Corazón de tamaño normal. No hay alteraciones pericárdicas. Vena cava superior permeable. Vía venosa por vía yugular interna derecha, con extremo distal a nivel de la vena cava superior. Hay adenopatías en la región yugular baja derecha, de hasta 15 mm. Múltiples lesiones óseas escleróticas de distribución difusa en el esqueleto torácico.

Impresión:
Nódulos pulmonares, adenopatías hiliares y mediastínicas. Múltiples lesiones óseas escleróticas. El aspecto sugiere una enfermedad neoplásica diseminada, considerar síndrome linfoproliferativo.